TC de tórax
Hallazgos: Examen con adecuada opacificación de la arteria pulmonar y sus ramas. No se observan defectos de llenado arterial pulmonar compatibles con trombos. Tronco de la arteria pulmonar de 25 mm de diámetro. Cámaras cardiacas de tamaño conservado, con relación VD/VI < 1. Pericardio sin alteraciones. No se observa derrame pleural. Grandes vasos mediastínicos sin alteraciones. No se identifican linfonodos mediastínicos aumentados de tamaño. Tráquea y bronquios principales permeables, con leve engrosamiento parietal concéntrico y con contenido líquido en vía aérea de bronquios principales, asociado a impactaciones mucosas de la vía aérea periférica, mayores en el lóbulo inferior derecho y opacidades centrolobulillares en ambas bases pulmonares. Bandas atelectásicas en el lóbulo medio. Rectificación de la columna.
Impresión: Examen sin evidencias de tromboembolismo pulmonar agudo. Signos de enfermedad de la vía aérea, asociada a bronquiolitis en ambas bases pulmonares, de probable origen inflamatorio - infeccioso. Considerar componente aspirativo.